INFORME DE TC DE TÓRAX
HALLAZGOS: Tráquea y bronquios principales permeables. focos de vidrio esmerilado parcheados en todos los lóbulos pulmonares, de predominio periférico y posterior, asociados a condensaciones periféricas posteriores de ambos lóbulos inferiores. No se identifica derrame pleural ni pericárdico. Corazón de tamaño normal. Grandes vasos mediastínicos de calibre conservado. Ateromatosis calcificada del arco aórtico y coronaria izquierda. Adenopatía subcarinal de 17 mm. No se identifican lesiones óseas traumáticas ni destructivas. Incidentalmente se observa esteatosis hepática y nódulo calcificado de 9 mm adyacente al segmento VI hepático, que impresiona ser apendicolito.
IMPRESIÓN: Neumonía multifocal, concordante con diagnóstico de sospecha. Ateromatosis aortocoronaria.